Informe de TC de tórax

Descripción de hallazgos:
Vía aérea principal permeable, con tubo endotraqueal bien posicionado. Ocupación con material mucoso de la ramificación basal del bronquio del LII. Endoprótesis esofágica sin cambios de posición, en la región supraesternal impresiona solución de continuidad con comunicación traqueoesofágica en un tramo de 35 mm cefalocaudal y 20 mm de ancho. Persisten focos de condensación bibasales, el izquierdo ha disminuido de tamaño. Han aparecido múltiples áreas parcheadas de vidrio esmerilado asociada a opacidades centrolobulillares, árbol en brote, focos de condensación lobulillar y quístes del espacio aéreo. Leve derrame pleural derecho. Derrame pericárdico. Silueta cardiaca y vasos mediastínicos de tamaño normal. Resto del examen sin cambios significativos que consignar. Catéter venoso central izquierdo, con lumen distal en vena cava superior.

Impresión:
Fístula traqueo esofágica en la porción supraesternal, coincidente con extremo proximal de endoprotesis. Focos de condensación lobulillar, árbol en brote, opacidades centrolobulillares y vidrio esmerilado bilateral, sugerente de bronquiolitis infecciosa, no presente en examen previo. Disminución de tamaño de foco de condensación LII.